TC de tórax
Antecedentes clínicos: Mesenquimopatía en estudio. Obs enfermedad pulmonar difusa.
Descripción de hallazgos: Tráquea y bronquios permeables. No se observan focos de condensación ni nódulos mayores de 4 mm. Granuloma calcificado en el lóbulo inferior izquierdo. No se observan signos de enfermedad pulmonar intersticial. Aorta torácica de trayecto y calibre conservado. Arteria pulmonar de calibre normal, mide 26 mm. Corazón de tamaño normal. Esófago de grosor conservado. Linfonodos hiliares y mediastínicos normales. Pectus excavatum. No se observan lesiones óseas destructivas o infiltrativas.
Impresión: Examen sin hallazgos de enfermedad pulmonar intersticial.